TOMOGRAFÍA COMPUTADA DE TÓRAX
DESCRIPCIÓN DE HALLAZGOS: Vía aérea principal permeable. Derrame pleural bilateral leve a moderado, mayor a derecha, sin cambios significativos. Atelectasia de gran parte de los lóbulos inferiores, de menor cuantía en el LII respecto a examen previo, sin cambios en el LID. No se observa condensaciones ni nódulos sospechosos. Grandes vasos mediastínicos permeables. Aumento de calibre de la aorta ascendente y del tronco de la arteria pulmonar, miden 42 y 33 mm., respectivamente. Corazón de tamaño conservado, no se observa derrame pericárdico. Linfonodos paracardíacos derechos de hasta 7 mm., sin cambios. Esqueleto torácico sin lesiones infiltrativas ni traumáticas evidentes. Catéter yugular izquierdo con extremo distal en vena innominada. Sonda enteral avanzada a abdomen.
IMPRESIÓN DIAGNÓSTICA: Leve a moderado derrame pleural bilateral, mayor a derecha, sin cambios. Atelectasia de lóbulos inferiores, con disminución en LII, sin cambios en LID. Dilatación de aorta ascendente y del tronco de la arteria pulmonar.